TC de tórax
Descripción de hallazgos: Se compara con TAC previo del 16 de marzo de 2011. La adenopatía hiliar superior derecha ha aumentado de tamaño. Actualmente mide 2.6 cm. en el eje mayor (medía 2,1 cm). El lumen del bronquio del lóbulo superior derecho se observa invadido por esta adenopatía, apreciándose impactación mucosa y dilatación de las estructuras bronquiales hacia distal. Ha aparecido una adenopatía hiliar inferior derecha que oblitera el lumen del bronquio intermedio, lo que ocasiona también impactación mucosa de bronquios segmentarios del lóbulo inferior derecho. No se observa nódulos pulmonares. No se observa derrame pleural. Silueta cardíaca de tamaño normal. Las estructuras vasculares mediastínicas no presentan alteraciones. Catéter subclavio izquierdo con su extremo distal en vena cava superior. Cámaras cardíacas de tamaño normal. No se observa derrame pericárdico.
Impresión: Adenopatías hiliares derechas con invasión de la vía aérea (lóbulo superior derecho y bronquio intermedio).